Informe de TC de tórax
Descripción de hallazgos: Vía aérea central permeable. Pulmones escasamente insuflados, sin imágenes de condensación o nódulos. Leve enfisema pulmonar. No observo nódulos ni masas pulmonares. Engrosamiento del plano de la pleura izquierda de predominio basal. Opacidad ovalada pleuroparenquimatosa en la cisura izquierda, probablemente atelectasia redonda. Corazón y vasos mediastínicos de calibre y trayecto normal, no se demostró adenopatías hiliares ni mediastínicas. No hay derrame pericárdico. No se demostró lesiones destructivas de esqueleto torácico.
Impresión: Engrosamiento del plano pleural y atelectasia redonda cisural a izquierda, probablemente post quirúrgicos, correlacionar con antecedentes. Leve enfisema pulmonar.